TC de tórax

Hallazgos:
Árbol tráqueo-bronquial principal permeable. Grandes vasos mediastínicos de trayecto normal. Tronco de la arteria pulmonar de 29 mm. de diámetro. Aorta con calcificaciones en su pared a nivel de arco aortico y aorta descendente. Corazón de tamaño normal. No se observa linfonodos mediastínicos aumentados de tamaño. Se observan opacidades en vidrio esmerilado asociada a líneas irregulares y reticulo fino de distribución periférica en língula, LM y lóbulos inferiores, sin panalización. Nódulos planos adosados de 13 y 7 mm con base en cisura menor. Impactacion mucosa bronquial en segmento posterior de lóbulo inferior izquierdo. Escaso enfisema paraseptal en lóbulos superiores. No se observa derrame pleural.

Impresión diagnóstica:
Leve compromiso pulmonar insterticial de patrón inespecífico. Nódulos pulmonares derechos compatibles con linfonodos. Mínimo enfisema.